Tomografía computada de tórax
Hallazgos: Examen técnicamente adecuado, con buena opacificación de la arteria pulmonar y sus ramas. No han aparecido defectos de llene en el árbol arterial pulmonar que sean compatibles con trombos. El tronco de la arteria pulmonar mide 29 mm de diámetro. Corazón aumentado de tamaño, con dilatación del VI y de ambas aurículas. Relación VD/VI <1. Mínima cantidad de líquido pericárdico, similar al estudio previo. El resto de los vasos mediastínicos de trayecto y calibre habitual. Adenopatía paratraqueal inferior derecha de 10 mm. No se observa derrame pleural. Árbol traqueobronquial principal permeable. No se observan focos de condensación ni nódulos. Sin lesiones óseas de aspecto agresivo. En las porciones visibles del abdomen se observa hematoma subcapsular renal izquierdo, conocido, de similares características en sus porciones visualizadas.
Impresión: Examen sin evidencia de tromboembolismo pulmonar. Tronco de la arteria pulmonar en el límite superior de la normalidad. Dilatación del VI y de ambas aurículas. Adenopatía mediastínica, inespecífica. Hematoma subcapsular renal izquierdo conocido, parcialmente visualizado, similar.